TC de tórax
Hallazgos: Tráquea y bronquios principales permeables. En el parénquima pulmonar no se observan nódulos, focos de condensación ni signos de enfermedad intersticial. En el mediastino los grandes vasos presentan configuración y calibre conservado. Corazón de tamaño normal. No se observan linfonodos mediastínicos aumentados de tamaño. En la región supraclavicular izquierda se observan al menos dos adenopatías, la mayor de ellas de 1.3 cm. En la glándula tiroides se aprecia una pequeña lesión hipodensa al lado izquierdo, que posiblemente corresponde a un quiste descrito en ecotomografía.
Impresión: No se observan hallazgos significativos en el parénquima o el mediastino. Adenopatías supraclaviculares. Sugiero controlar y eventual estudio histológico.